Informe de TC de tórax
Hallazgos: Estudio con artefactos de movimiento y pulmones hipoinsuflados. Árbol traqueo-bronquial principal permeable, con secreciones traqueales y desviación de la tráquea a derecha por secuelas atelectásicas retráctiles apicales, sin cambios respecto a estudio previo. Atelectasia cicatricial completa del lóbulo superior derecho y lóbulo medio, y parcial del lóbulo superior izquierdo, asociadas a bronquiectasias por tracción, sin cambios. Persisten áreas parcheadas de aumento de la densidad en vidrio esmerilado con patrón en mosaico de perfusión. Nódulos centrolobulillares, algunos con patrón en árbol en brote, de distribución difusa, similar a estudio previo. En lóbulo inferior derecho se aprecia una opacidad focal en vidrio esmerilado que no era evidente en estudio previo. No se observa derrame pleural ni neumotórax. Corazón de tamaño normal. Calcificación del plano valvular aórtico y de arterias coronarias. Leve derrame pericárdico de similar cuantía. Leve aumento del calibre del tronco de la arteria pulmonar, mide 31 mm, sin cambios. Ateromatosis cálcica aórtica y de vasos supraaórticos. Adenopatías calcificadas subcarinales y paratraqueales izquierdas, sin cambios. Esqueleto torácico sin lesiones traumáticas ni infiltrativas evidentes. Marcada incurvación escoliótica de la columna dorsolumbar de convexidad derecha. Hernia hiatal con ascenso del fondo gástrico, sin cambios.
Impresión: Alteración de la arquitectura pulmonar con extensas atelectasias cicatriciales retractiles de lóbulos superiores y lóbulo medio. Alteración difusa de la vía aérea de patrón obliterativo - hipersecretor. Opacidad focal nueva en vidrio esmerilado en lóbulo inferior derecho de aspecto inflamatorio - Infeccioso, inespecífica. Leve dilatación del tronco de la arteria pulmonar, sin cambios. Ateromatosis aórtica y de vasos supraaórticos. Incurvación escoliótica dorsolumbar. Hernia hiatal.